Descripción de hallazgos:
Árbol traqueo-bronquial principal permeable. Pulmones adecuadamente insuflados, sin imágenes de condensación ni nódulos. Superficies pleurales y pericardio sin alteraciones. Corazón de tamaño normal. Grandes vasos mediastínicos de trayecto y calibre normales. Tenue ateromatosis mixta de aorta torácica. Se observan defectos de llene centrales con leve dilatación de ramas para los segmentos laterales de los lóbulos superiores en forma bilateral. No se observan linfonodos mediastínicos aumentados de tamaño. Esqueleto torácico sin lesiones traumáticas ni infiltrativas evidentes.

Impresión diagnóstica:
Signos sugerentes de tromboembolismo pulmonar bilateral en ramas para segmentos laterales de los lóbulos superiores.